TC de tórax
Hallazgos: Árbol tráqueo-bronquial principal permeable. Grandes vasos mediastínicos de trayecto normal. Aumento del diámetro del tronco de la arteria pulmonar alcanzando un diámetro de 3,1 cm Ateromatosis cálcica de la arteria aórtica. Extenso compromiso pulmonar difuso caracterizado por panalización, bronquiectasias por tracción y engrosamiento reticular intralobulillar, con gradiente cefalo-caudal. No se observa derrame pleural. No se observa linfonodos mediastínicos aumentados de tamaño. Corazón de tamaño normal. Masa de densidad grasa de 7,2 x 7 x 3,2 cm, en región subcutánea preesternal.
Impresión diagnóstica: - Enfermedad pulmonar difusa con elementos de fibrosis, con características típicas de UIP. - Tumor de estirpe lipomatoso en región preesternal. - Ateromatosis cálcica de la aorta